TC de tórax
Hallazgos: Vía aérea principal permeable. Tubo traqueal en posición baja, a 11 mm de la carina. Extensos focos de condensación heterogéneos que comprometen el segmento posterior del lóbulo superior derecho, gran parte del lóbulo superior izquierdo y la totalidad del lóbulo medio y lóbulos inferiores, estos focos se asocian a dilatación bronquial y bronquiolar cilíndrica, especialmente en las bases. Leve enfisema pulmonar paraseptal. Líquido pleural laminar bilateral. Pequeño nódulo hipodenso tiroideo izquierdo. Grandes vasos mediastínicos permeables. Dilatación del tronco de la arteria pulmonar, mide 31 mm. Corazón levemente aumentado tamaño a expensas de la aurícula izquierda. No se observa derrame pericárdico. Linfonodos mediastínicos prevasculares, paratraqueales superiores e inferiores bilaterales y subaórticos aumentados de tamaño hasta 11 mm. Sonda enteral avanzada a abdomen. Catéteres centrales derechos con extremos en vena cava superior. Marcapasos subcutáneo en región pectoral izquierda, con extremos de electrodos en aurícula derecha y tercio apical del VD. Sin lesiones óseas de carácter agresivo. Dilatación de la vía biliar intra y extrahepática, así como la vía biliar intrapancreática. Nódulo hipodenso cortical renal izquierdo de aspecto quístico. Masa renal superior derecha, parcialmente valorable en este estudio. Nódulo suprarrenal derecho de 18 mm. Divertículos en las porciones valorables del colon descendente, sin signos de complicación.
Impresión: Extensos focos de condensación bilaterales; la presencia de bronquiectasias en su espesor puede estar dada por enfermedad pulmonar difusa de base, lo que debe evaluarse una vez resueltos los focos de condensación. Dilatación de la arteria pulmonar. Adenopatías mediastínicas. Pequeño nódulo tiroideo izquierdo. Tubo traqueal en posición baja.